INFORME DE TC DE TÓRAX
HALLAZGOS: Tráquea y bronquios principales permeables. Moderado a severo enfisema centrolobulillar. En el parénquima se observa múltiples nódulos de distintos tamaños distribuidos al azar, compatibles con metástasis. Se miden 4 de ellos de mayor tamaño, tres de los cuales se ubican en el lóbulo inferior derecho, miden 2,3, 1,6 y 1,6 cm en los segmentos superior, anterior y lateral respectivamente. A izquierda se mide un nódulo central adyacente al hilio que mide 2,2 cm. Leve derrame pleural bilateral y condensación atelectásica de las regiones posteriores en los lóbulos inferiores. Grandes vasos de configuración y calibre conservado. Ateromatosis aórtica y de arterias coronarias. Corazón de tamaño normal. En la vena cava inferior se observa un trombo tumoral que se extiende desde la vena renal hasta el límite en la aurícula derecha.
IMPRESIÓN: Múltiples nódulos pulmonares bilaterales, compatibles con metástasis. Leve derrame pleural bilateral y condensación atelectásica. Trombosis tumoral de la vena cava inferior. Ateromatosis aórtica y de arterias coronarias.